Hallazgos:
Tráquea y bronquios principales permeables. Pulmones adecuadamente insuflados. No se observan imágenes de condensación ni nódulos. Superficies pleurales lisas, sin derrame. Grandes vasos mediastínicos de trayecto y calibre conservado. Linfonodo hiliar derecho calcificado, que mide 9 mm. Resto de linfonodos mediastínico e hiliares sin alteraciones. Corazón de tamaño conservado. Pericardio sin alteraciones. En mediastino anterior e insinuandose hacia región cervical, caudal a la glándula tiroides, se observa una masa quística que se extiende hasta el origen de los vasos supraaórticos, que mide 46 x 36 x 30 mm en sus ejes transverso, longitudinal y anteroposterior respectivamente, que se amolda a las estructuras vasculares mediastínicas, sin desplazarlos.

Impresión:
Masa quística en la región cervico- mediastínica anterior. Considerar como posibilidad diagnóstica un linfangioma.